Hallazgos: Se logra adecuado contraste a nivel de arteria pulmonar y ramas segmentarias. Presencia de defectos de llenado centrales de algunas ramas segmentarias basales del LID, en rama para el segmento anterior de lóbulo superior derecho, ramas subsegmentarias anteriores del lóbulo superior y izquierdo y en rama basal anteromedial del lóbulo inferior izquierdo compatibles con trombos. Arteria pulmonar a nivel de la bifurcación de calibre normal. Cámaras cardiacas de tamaño normal, sin desviación de septo y con relación VD/VI menor a 1. Grandes vasos mediastínicos de trayecto y calibre normal. Calcificaciones parietales aórticas. Árbol tráqueo-bronquial principal permeable. Bronquiectasia cilíndrica en el segmento apicoposterior del LSI, sin signos de complicación. Parénquima pulmonar sin focos de condensación ni nódulos mayores a 5 mm. Bandas atelectásicas bibasales, mayor a izquierda. Superifcies pleurales lisas. No hay evidencias de derrame pleural. Linfonodos mediastínicos de tamaño normal. Pequeña hernia hiatal por deslizamiento. Nódulo calcificado tiroideo izquierdo.
Impresión: Tromboembolismo pulmonar segmentario bilateral de aspecto agudo. No hay signos de sobrecarga del VD. Bronquiectasia aislada en el LSI. Pequeña hernia hiatal. Ateromatosis aórtica.